TC de tórax

Hallazgos:
Artefacto de movimiento que degrada la calidad de la imagen. Árbol traqueo-bronquial principal permeable. No se observa focos de condensación ni nódulos mayores de 4 mm. Superficies pleurales y pericardio sin alteraciones. Corazón de tamaño normal. Grandes vasos mediastínicos de trayecto y calibre normales. Ateromatosis cálcica aorto coronaria y de troncos supra aórticos. Calcificaciones de la válvula aórtica. No se observan linfonodos mediastínicos aumentados de tamaño. Deformidad cóncava de la plataforma inferior de la vértebra L1, asociada a fenómenos degenerativos discales. No se observa lesión infiltrativa en el esqueleto torácico.

Impresión diagnóstica:
Examen sin evidencia de diseminación torácica. Ateromatosis cálcica aorto coronaria y de troncos supra aórticos.